Tomografía computada de tórax

Hallazgos:
Tráquea y bronquios principales permeables. Pulmones expandidos, sin imágenes de condensación. Nódulo pulmonar de 5 mm en el segmento lateral del lóbulo medio, parcialmente calcificado. Compromiso pulmonar difuso caracterizado por opacidad reticular fina, intralobulillar, de distribución periférica, con discreto gradiente cráneo caudal, sin panalización, se asocia a finas bronquiectasis por tracción. Corazón y vasos del mediastino de calibre y trayecto normal, escasa calcificación de la raíz aórtica. No hay derrame pleural ni pericárdico. No se observo lesiones óseas. Incidentalmente de ve tiroides aumentado de tamaño de aspecto nodular.

Impresión:
Bocio nodular. Ateromatosis de la aorta. Enfermedad pulmonar difusa con elementos de fibrosis, patrón de posible UIP. Nódulo pulmonar de aspecto benigno en el lóbulo medio (parcialmente calcificado).